Hallazgos: Catéter venoso central yugular derecho con extremo distal en unión cavoatrial. Stent metálico en vena braquicefálica izquierda, bien expandido y permeable. Defecto de llene de la vena yugular interna derecha compatible con trombo, que se extiende hasta la confluencia con la vena subclavia. Ambas venas subclavias, vena yugular izquierda, y vena cava superior son permeables. Tráquea y bronquios principales permeables, de calibre normal. Pulmones adecuadamente insuflados. Sin condensación, nódulos, derrame pleural ni neumotórax. No se observa linfonodos mediastínicos mayores de 10 mm. Corazón de tamaño normal. Sin derrame pericárdico. Grandes vasos mediastínicos de trayecto y calibre normal. Placas de ateromatosis calcificadas en arco aórtico. Áreas escleróticas en cuerpos vertebrales dorsales medios, probablemente en relación a enfermedad renal de base.
Impresión: Trombosis de la vena yugular derecha de aspecto reciente.